Antecedentes clínicos de seminoma testicular. Se dispone tomografía computada de marzo del 2018. Hallazgos. Tráquea y bronquios de calibre normal, permeables. Se ha agregado en las opacidades en banda en las bases pulmonares, posiblemente hipoventilatorias. No se observa lesiones nodulares pulmonares ni áreas de condensación. Mínimo enfisema pulmonar centrolobulillar. Superficies pleurales lisas. Corazón de tamaño normal. Arteria pulmonar de calibre conservado. Aorta de calibre y trayecto normales. No se han agregado adenopatías mediastínicas. Discreta hernia hiatal por deslizamiento. No se han agregado lesiones óseas destructivas.

Impresión diagnóstica:
No hay evidencias de compromiso metastásico en tórax. Mínimo enfisema pulmonar.